TOMOGRAFÍA COMPUTADA DE TÓRAX
HALLAZGOS: Artefacto de movimiento respiratorio, lo que disminuye la calidad de imagen. Tráquea y bronquios principales permeables. Persiste el nódulo observado en el segmento anterior del lóbulo superior derecho (imagen 84) de 3 mm y el nódulo de 2 mm en el segmento lingular. Los otros nódulos anteriormente descritos ya no se observan. Enfisema paraseptal leve. No se observan focos de condensación. Bandas atelectásicas subsegmentarias basales izquierdas. No se observa derrame pleural ni pericárdico. Corazón de tamaño conservado. Ateromatosis aórtica y coronaria. Las adenopatías diafragmáticas anteriores y axilares bilaterales de similar tamaño. No se observan lesiones óseas traumáticas ni destructivas. Catéter central derecho con extremo distal en vena cava superior.
IMPRESIÓN: Dos pequeños nódulos pulmonares sin cambios. Adenopatías axilares derechas y diafragmáticas anteriores, estables. Enfisema pulmonar. Ateromatosis aórtica y coronaria.